INFORME DE TC DE TÓRAX
HALLAZGOS: Árbol tráqueo-bronquial principal permeable. Dilatación del tronco de la arteria pulmonar, mide 31 mm. Resto grandes vasos mediastínicos de trayecto y calibre normal. Calcificaciones en arteria coronaria DA. Pulmones bien insuflados, sin imágenes de condensación. Opacidad lineal irregular apical derecha asociada a nódulo calcificado de 7 mm, de aspecto residual. Múltiples nódulos (al menos 10) pulmonares sólidos bilaterales distribuídos al azar en todos los lóbulos, el mayor de 11 mm en el segmento lingular inferior. No se observa derrame pleural. No se observan linfonodos mediastínicos mayores de 10 mm. Corazón de tamaño normal.
IMPRESIÓN: Nódulos pulmonares múltiples de naturaleza indeterminada. Signos de hipertensión pulmonar. Ateroma calcificado coronario.